Tomografía computada de tórax
Antecedentes clínicos: Covid-19. Se compara con tomografía del 13 de abril de 2020.
Hallazgos: Vía aérea permeable. Han aparecido opacidades de relleno alveolar bilaterales periféricas, de predominio en el tercio medio e inferior de ambos pulmones, mayor a derecha con algunos focos de vidrio esmerilado parcheados y otros en relación a las condensaciones. No se observan lesiones nodulares o excavación. No se observa derrame pleural. Aorta de trayecto y calibre conservado. Arteria pulmonar de calibre normal. Ganglios mediastínicos han aumentado de tamaño al comparar con estudio anterior, miden hasta 12 mm en el eje menor. Grandes vasos y corazón normales. No observo evidentes imágenes de tromboembolismo. Estructura ósea sin lesiones destructivas o infiltrativas.
Impresión diagnóstica: Extensas áreas de condensación pulmonar periférica y vidrio esmerilado concordante con el antecedente de neumonía viral. Aparición de adenopatías hiliares o mediastínicas.